HALLAZGOS: Vía aérea principal permeable. No se observa imágenes de condensación. Persisten algunos nódulos pulmonares bilaterales de hasta 3 mm, sin variaciones respecto a examen previo. No se observa derrame pleural. Grandes vasos mediastínicos de calibre conservado. Corazón de tamaño normal. Linfonodos mediastínicos de tamaño normal. Reservorio de quimioterapia en pared torácica anterior derecha, con catéter con extremo insinuado en aurícula derecha.
IMPRESIÓN: Pequeños nódulos pulmonares bilaterales, estables en tamaño.